Hallazgos:
Árbol traqueo-bronquial principal permeable. Pulmones disminuidos de volumen, con extensas opacidades en vidrio esmerilado y reticulares, asociadas a bronquiectasias y bronquiolectasias por tracción, con compromiso peribroncovascular y periférico, el vidrio esmerilado y el retículo de los lóbulos inferiores actualmente corresponde a extensa paralización, mayor a derecha. Todos estos hallazgos han aumentado significativamente respecto a examen previo. No se observa nódulos de aspecto sospechoso. No se observa derrame pleural. Pericardio fino. Corazón de tamaño conservado. Grandes vasos mediastínicos de trayecto conservado. Tronco de arteria pulmonar mide 36 mm en su eje transverso. La aorta ascendente mide 32 mm en el mismo plano. Ateromatosis cálcica aórtica. Linfonodos mediastínicos y axilares discretamente aumentada de tamaño, sin cambios. Pequeña hernia hiatal por deslizamiento, sin cambios. No se observa lesiones óseas traumáticas ni infiltrativas.

Impresión:
Enfermedad pulmonar intersticial fibrosante, concordante con diagnósticos de referencia, que ha aumentado significativamente respecto a examen previo. Dilatación del tronco arterial pulmonar, sugerente de hipertensión pulmonar. Ateromatosis aórtica. Hernia hiatal.